Hallazgos:
Tráquea y bronquios principales permeables. Parénquima pulmonar sin condensaciones. Nódulos pulmonares sólidos en el segmento lateral del lóbulo medio (3 mm) y en el segmento basal posterior del lóbulo inferior izquierdo (4 mm), sin cambios respecto a examen previo. Nódulo de 6 mm con broncograma aéreo en el segmento basal posterior del lóbulo inferior izquierdo, sin variaciones. Tenues imágenes micronodulares poco definidas en la periferia de los lóbulos superiores, que pudieran estar en contexto de hábito tabáquico. Opacidades pulmonares en vidrio esmerilado periféricas y pequeñas calcificaciones en el lóbulo inferior derecho sin cambios. Superficies pleurales y mediastínicas sin alteraciones. Corazón de tamaño normal. Calcificaciones en arterias coronarias. Grandes vasos mediastínicos de calibre y trayecto conservado. Algunas placas de ateroma calcificadas en arco aórtico y troncos supraaórticos. No se observan linfonodos mediastínicos aumentados de tamaño. Esqueleto torácico sin alteraciones. Hernia diafragmática posterior bilateral con contenido adiposo. Material lineal denso a nivel de la línea alba superior.

Impresión:
Nódulos pulmonares bilaterales de naturaleza indeterminada, estables en tamaño respecto a examen previo. Ateromatosis cálcica aórtica y coronaria.